Descripción de hallazgos: Árbol tráqueo-bronquial principal permeable. Grandes vasos mediastínicos de trayecto y calibre normal. Pulmones bien insuflados, sin sombras de condensación . Finas imágenes lineales de aspecto residual en ambos lobulos inferiores. Pequeños nódulos calcificados menores de 3 mm de diámetro en el segmento apicoposterior del lobulo superior izquierdo y segmento superior del lobulo inferior derecho . No se observa derrame pleural. No se observa linfonodos mediastínicos aumentados de tamaño. Corazón de tamaño normal.
Impresión diagnóstica: Examen sin hallazgos patológicos significativos.